TC de tórax

Hallazgos:
Tráquea y bronquios de calibre normal, permeable. Incremento de tamaño y aparición de nuevos nódulos pulmonares bilaterales de hasta 13 mm el mayor en la actualidad ubicado en segmento lingular inferior, que midían previamente 5mm. No se han agregado áreas de condensación. No hay evidencias de derrame pleural. Se han agregado algunos nódulos pleurales calcificados en el lado izquierdo de hasta 6mm. Corazón de tamaño y configuración normales. Arteria pulmonar de calibre conservado. Incremento de tamaño de adenopatías peritraqueal derecha a nivel cervical bajo, así como en hilio pulmonar izquierdo de hasta 11 mm en la actualidad, la que mide previamente en 5 mm. Catéter de quimioterapia yugular derecho con extremo distal en vena cava superior. Glándula tiroides sin variación. No se han agregado lesiones óseas.

Impresión diagnóstica:
Control osteosarcoma. Incremento de tamaño y número de múltiples nódulos pulmonares bilaterales y de lesiones pleurales izquierdas de carácter secundario. Incremento de tamaño de adenopatías mediastínicas y en el hilio pulmonar izquierdo. Resto sin cambios.